Informe de TC de tórax

Hallazgos:
Árbol traqueo-bronquial principal permeable. Imágenes de relleno alveolar en regiones posteriores de ambos lóbulos superiores e inferiores, de mayor severidad en lóbulo inferior derecho, en algunas zonas con patrón perilobulillar. Enfisema paraseptal bilateral leve. No se observan nódulos sospechosos de diseminación secundaria. Pequeño derrame pleural derecho intracisural. No se observa derrame pericárdico. Corazón de tamaño normal. Placa ateromatosa del origen de la coronaria derecha. Grandes vasos mediastínicos de calibre y trayecto normales. Ateromatosis aortica leve. Adenopatías subcarinales y en el hilio pulmonar derecho de hasta 10 mm no confluentes, pueden ser reactivas. Esqueleto torácico sin lesiones traumáticas ni infiltrativas evidentes.

Impresión diagnóstica:
Extensas opacidades de relleno alveolar de predominio basal, aspecto sugerente de neumonía organizada. Derrame pleural derecho leve. Adenopatías mediastínicas e hiliares derechas, probablemente reactivas. Enfisema pulmonar leve. Ateromatosis arto-coronaria.